INFORME DE TC DE TÓRAX

DESCRIPCIÓN DE HALLAZGOS:
Árbol traqueo-bronquial principal permeable. Pulmones adecuadamente insuflados, no se observa imágenes de condensación. Pequeños nódulos de 3 mm en segmentos lateral del LM (imagen 148), basal anterior del LID (imagen 176), y basal posterior del lóbulo inferior derecho (imagen 238). Superficies pleurales y pericardio sin alteraciones. Corazón de tamaño normal. Grandes vasos mediastínicos de trayecto y calibre normales. No se observa linfonodos mediastínicos aumentados de tamaño. Linfonodos axilares derechos de hasta 12 mm. Esqueleto torácico sin lesiones traumáticas ni infiltrativas evidentes. Nódulo hipodenso de contornos lobulados en la mama derecha, de aproximadamente 30 mm en su diámetro mayor, concordante con diagnóstico de referencia.

IMPRESIÓN:
Pequeños nódulos pulmonares derechos, inespecíficos.